Hallazgos: Vía aérea principal permeable. Atelectasias en banda en los lóbulos inferiores. No se observa condensaciones ni nódulos pulmonares sospechosos. Leve derrame pleural izquierdo. Grandes vasos mediastínicos permeables y de calibre normal. No se observa cambios inflamatorios periaórticos en el tórax ni colecciones mediastínicas. Corazón de tamaño normal, no se observa derrame pericárdico. Linfonodos prevasculares izquierdos levemente aumentados de tamaño hasta 10 mm. Linfonodo calcificado axilar izquierdo. Sonda enteral avanzada a abdomen. Catéter yugular derecho con extremo distal en vena cava superior. No se observa lesiones óseas traumáticas o destructivas.
Impresión: Leve derrame pleural izquierdo.